Tomografía computada de tórax
Descripción de hallazgos: Árbol tráqueo-bronquial principal permeable, con algunas secreciones en su lumen. Opacidades en vidrio esmerilado bibasales con algunos septos interlobulillares engrosados mayor a derecha, donde se asocia a pequeños focos de relleno alveolar periféricos. Enfisema centrolobulillar y algunas imágenes quísticas distribuidas por todo el parénquima. Derrame pleural bilateral moderado, algo mayor a derecha asociado a condensación atelectásica de segmentos basales posteriores. Bandas atelectásicas de aspecto residual en lóbulo superior derecho y medio. Linfonodos mediastínicos paratraqueales superiores e inferiores bilaterales y subcarinales de hasta 9mm, algunos de ellos calcificados. Grandes vasos mediastínicos de trayecto y calibre normal. Placas ateromatosas calcificadas aorto-coronarias. Corazón levemente aumentado de tamaño.
Impresión: Signos de edema intersticial pulmonar. Derrame pleural bilateral de moderada cuantía asociado a atelectasia de segmentos basales. Enfisema pulmonar. Ateromatosis aorto-coronaria.